TC de tórax

Hallazgos:
Ha disminuido el derrame pleural bilateral, actualmente laminar. Vía aérea principal permeable. No se observa focos de condensación. Ha aparecido vidrio esmerilado parcheado peribroncovascular central bilateral y leve engrosamiento septal en los lóbulos superiores. Nódulo de 3 mm en el segmento apical del lóbulo superior derecho (74). Quiste aéreo de pared fina peribroncovascular en el segmento basal lateral del lóbulo inferior izquierdo, de 14 mm, inespecífico. Grandes vasos mediastínicos permeables y de calibre normal. Placas de ateroma parietales aórticas y en troncos supraaórticos, en la aorta descendente predominantemente no calcificadas, de superficie ulcerada. Corazón de tamaño normal. No se observa derrame pericárdico. No se identificaron adenopatías ni lesiones óseas de carácter agresivo. Exostosis y posible secuela traumática del tercer arco costal posterior derecho y secuelas de fracturas de arcos costales anteriores izquierdos.

Impresión:
Pequeño nódulo pulmonar derecho, de naturaleza indeterminada. Resolución casi completa del derrame pleural. Vidrio esmerilado y engrosamiento septal bilaterales, pudieran reflejar edema pulmonar. Ateromatosis aórtica, con placas ulceradas en aorta descendente.